TOMOGRAFÍA COMPUTADA DE TÓRAX
HALLAZGOS: Aorta torácica de calibre normal en los distintos segmentos: Raíz aórtica de morfología tricúspide. Anillo: 25 mm. Senos: 39 mm. Unión seno-tubular: 29 mm. Aorta ascendente: diámetro máximo 37 mm. El arco aórtico es de calibre normal, presentando un origen conjunto del tronco arterial braquio-cefálico y la carótida común izquierda. Troncos supraaórticos permeables con ateroma leve no complicado. Aorta descendente de calibre normal. Escasas placas ateromatosas de superficie lisa en el arco y segmento descendente de la aorta torácica. Orígenes coronarios de ubicación convencional, arterias coronarias de calibre normal y permeables en segmentos proximales, dominancia coronaria izquierda. Corazón moderadamente aumentado de tamaño en forma global, no hay trombos intracavitarios, en especial la orejuela izquierda se ve permeable. El tronco de la arteria pulmonar aumentado de calibre normal hasta 35 mm, permeable en segmentos proximales. Pequeña calcificación del aspecto más inferior del anillo valvular mitral. Pulmones poco insuflados, presentando atenuación levemente inhomogénea. El drenaje venoso pulmonar es normal. No observo derrames pleural ni pericárdico. Tiroides aumentada de tamaño, de superficie nodular. No observo adenopatías mediastínicas.
IMPRESIÓN: Ateromatosis aórtica. Moderada cardiomegalia. Signos de hipertensión pulmonar. Bocio difuso.